TC DE TÓRAX

DESCRIPCIÓN DE HALLAZGOS:
Árbol tráqueo-bronquial principal permeable. Grandes vasos mediastínicos de trayecto normal. Aorta torácica elongada con calcificaciones parietales. La aorta ascendente mide 39 mm, descendente mide 35 mm y tronco de la arteria pulmonar mide 24 mm. No se observa flap de disección. Pulmones bien insuflados. Presenta leve enfisema paraseptal y retículo periférico con bronquiectasias por tracción asociado a osteofito vertebral. Condensación basal posterior derecha y del segmento superior del lóbulo inferior derecho. Quiste pulmonar basal izquierdo. No se observa derrame pleural. No se observa linfonodos mediastínicos aumentados de tamaño. Corazón de tamaño normal. Se observa focos de aumento de la densidad en T3 y T4, además de 5ta costilla izquierda sugerentes de implante secundarios.

IMPRESIÓN:
Foco de condensación basal posterior derecho y en el segmento superior del lóbulo inferior dercho. Leve enfisema pulmonar. Elongación y dilatación de aorta torácica descendente, con calcificaciones calcicas parietales. Metástasis óseas.